Tomografía computada de tórax

Hallazgos:
Lobectomía superior izquierda. No se observa masa en la zona del muñón bronquial. En el segmento apical del lóbulo superior derecho se identifica un nódulo con atenuación en vidrio esmerilado de 5 mm de diámetro, sin variaciones. En el segmento superior del lobulo inferior derecho se identifica 2 nódulos con atenuación en vidrio esmerilado, de 5 mm de diámetro, sin variaciones. En el segmento basal anterior del lóbulo inferior derecho se identifica un nódulo periférico adyacente a la cisura, de aproximadamente 3,7 mm de diámetro con atenuación en vidrio esmerilado, sin variaciones. En el segmento basal lateral del lóbulo inferior izquierdo se identifica un nódulo de 4 mm de diámetro, sin variaciones. En el lóbulo medio se identifica un nódulo adosado a la superficie pleural de 3,6 mm de diámetro, sin variaciones. En el segmento basal posterior del lóbulo inferior derecho se identifica un nódulo adosado a la superficie pleural de 6 mm de diámetro, sin variaciones. } En el segmento superior del lobulo inferior izquierdo se identifica un nodulo de 4 mm de diámetro, que en análisis retrospectivo, ya estaba presente en examen previo. Remanente de tejido timico en mediastino anterior. No se observa linfonodos mediastínicos aumentados de tamaño.

Impresión:
Control de Ca pulmonar operado. No se observa signos de recidiva local. Nodulos pulmonares bilaterales estables en tamaño.